INFORME DE TC DE TÓRAX

HALLAZGOS:
Árbol traqueo-bronquial principal permeable. Pequeños defectos irregulares en el especto anteromedial de la pared del bronquio fuente derecho y no puntiforme anterior del tercio medio de la tráquea, sin identificar roturas categóricas. Pulmones adecuadamente insuflados, sin imágenes de condensación ni nódulos. Superficies pleurales y pericardio sin alteraciones. Corazón de tamaño normal. Grandes vasos mediastínicos de trayecto y calibre normales. No se observan linfonodos mediastínicos aumentados de tamaño. Leve neumomediastino en región subcarinal que diseca las estructuras del hilio derecho. No se observan colecciones. Pequeña hernia hiatal. Esqueleto torácico sin lesiones de aspecto agresivo.

IMPRESIÓN:
Neumomediastino leve. Discretas irregularidades parietales del bronquio fuente derecho sin solución de continuidad categórica.